TOMOGRAFÍA COMPUTADA DE TÓRAX
HALLAZGOS: Examen con artefacto de movimiento, lo que limita la interpretación de la imagen, en estas condiciones: Adecuada opacificación de la arteria pulmonar y sus ramas. No se observan defectos de llene en el árbol arterial pulmonar compatibles con trombos. Tronco de la arteria pulmonar de 26 mm de diámetro. Cámaras cardiacas de tamaño conservado, con relación VD/VI < 1. Grandes vasos mediastínicos sin alteraciones. Ateromatosis del cayado aórtico y de la Aorta torácica descendente. No se observan linfonodos mediastínicos aumentados de tamaño. Pericardio sin alteraciones. Tráquea permeable, destaca en su segmento intratorácico disminución de su diámetro transverso en el eje coronal, en disposición “ en vaina de sable”, sugerente de enfermedad pulmonar obstructiva crónica, Destaca engrosamiento de las paredes de los bronquios fuentes principales, así como de los bronquios para los diferentes lóbulos pulmonares. Bula apical izquierda de 20 x 9 mm. Difuso enfisema centroacinar de predominio en lóbulos superiores. Se observan cuatro nódulos en el segmento apical del lóbulo superior derecho. El primer nódulo, de disposición subpleural, mide 4.7 x 4.2 mm. El segundo nódulo, sólido, con densidad de partes blandas, de parcial caracterización respecto al contraste en este estudio sin fase contrastada, mide 5.3 x 6.6 mm de diámetros mayores. En situación anterior al nódulo antes descrito, se observa otro nódulo sólido, el cual mide 4.8 x 3.5 mm de diámetros mayores. El cuarto nódulo, mide 6.5 x 6.9 mm e impresiona presentar broncograma aéreo. Imagen lineal oblicua y densa en el lóbulo inferior derecho, con discreto contenido con densidad de partes blandas adyacentes, que impresiona de aspecto residual. Nódulo de 15 x 4 mm en el segmento inferior de la lingula, de disposición subpleural. No se observan imágenes de condensación. Acuñamiento anterior del cuerpo vertebral de T5 Incidentalmente se identifica en el parénquima hepático, en el segmento IV, una lesión focal de comportamiento hipovascular, la cual mide 20 x 19 mm de diámetros mayores. Se observa otra lesión focal de similares características en el segmento VII, la cual mide 10 x 5 mm. Vesícula biliar con múltiples cálculos calcificados. Aneurisma de la arteria esplénica, parcialmente calcificado.
IMPRESIÓN: Examen sin evidencias de tromboembolismo pulmonar. Nódulos pulmonares, que pueden estar en contexto de patología de referencia, sin embargo estos hallazgos se deben correlacionar con exámenes previos del paciente. Lesiones focales hepáticas, sugerentes de diseminación segundaria. Enfisema pulmonar. Signos tomográficos sugerentes de enfermedad pulmonar obstructiva crónica. Acuñamiento anterior de T5 Ateromatosis aórtica. Colelitiasis.